HALLAZGOS:
Traquea y bronquios permeables, de calibre conservado. Parénquima pulmonar de estructura normal, sin focos de condensación ni nódulos mayores de 3 mm. Banda lineal de aspecto atelectásico subsegmentario basal bilateral. No se observa derrame pleural. La aorta ascendente mide 41 mm. y la descendente 28 mm. El tronco de la arteria pulmonar principal mide 25 mm. Placa de ateroma calcificada en la pared aórtica y en arterias coronarias. En la aorta descendente se observan placas de ateroma solevantadas, de baja densidad, potencialmente inestables. Corazón con aumento de tamaño de la aurícula izquierda. No se observan trombos intracavitarios. Leve derrame pericárdico. Linfonodos hiliares y mediastínicos normales.

IMPRESIÓN DIAGNÓSTICA:
Leve aumento de calibre de la aorta ascendente. Arteriosclerosis aórtica y de arterias coronarias. Placas de ateroma potencialmente inestables en la aorta descendente. Leve derrame pericárdico.